Informe de TC de tórax
Hallazgos: No se observa lesiones pulmonares medibles (target). Pequeño nódulo de 3 mm de diámetro en el lóbulo superior derecho, sin variaciones. No han aparecido nuevos nódulos pulmonares. Placas pleurales calcificadas bilaterales sin cambios. Imagen lineal residual en el lobulo inferior izquierdo. No se observan linfonodos mediastínicos aumentados de tamaño. Grandes vasos mediastínicos sin alteraciones. Cámaras cardiacas de tamaño normal. No se observa derrame pleural. No se observa derrame pleural. Esqueleto visible sin alteraciones.